TC de tórax

Descripción de hallazgos:
Árbol tráqueo-bronquial principal permeable. Escasas secreciones traqueales. Engrosamiento bronquial difuso, con algunas áreas de dilatación bronquial. Opacidades en vidrio esmerilado parcheadas bilaterales, de predominio peribroncovascular, asociado a focos de condensación bilaterales de morfología nodular, algunos de ellos cavitados, el más grande en el segmento apicoposterior del lóbulo superior izquierdo, de 23 mm. Nódulos centrolobulillares, algunos con disposición árbol en brote, principalmente en el segmento apical de lóbulo superior derecho y en lóbulo medio. Derrame pleural marginal izquierdo. Pericardio sin alteraciones. Placas ateromatosas calcificadas aorto-coronarias de los vasos supraaórticos. Corazón de tamaño normal. No se observa linfonodos mediastínicos aumentados de tamaño. Cambio degenerativo de la columna dorsal. Aumento del tamaño tiroideo.

Impresión diagnóstica:
Extensos focos de vidrio esmerilado y condensación multifocales, algunas de ellas en excavadas, compatible con un compromiso inflamatorio-infeccioso. Mínimo derrame pleural izquierdo. Ateromatosis cálcica aortocoronaria y de los vasos supraaórticos. Bocio tiroideo.